Informe de TC de tórax

Hallazgos:
Árbol traqueo-bronquial principal permeable. No se observa focos de condensación ni nódulos mayores a 4 mm. Tampoco se observa las opacidades en vidrio esmerilado en lóbulos superiores, que estaban presentes en el último examen disponible. Superficies pleurales y pericardio sin alteraciones. Corazón de tamaño normal. Grandes vasos mediastínicos de trayecto y calibre normales. Tronco de la arteria pulmonar con diámetro en límite normal alto, alcanza 29 mm. No se observa linfonodos mediastínicos aumentados de tamaño. Esqueleto torácico sin lesiones traumáticas ni infiltrativas evidentes.

Impresión:
Examen sin hallazgos de significado patológico. En especial, sin evidencia de adenopatías torácicas.